TOMOGRAFÍA COMPUTADA DE TÓRAX
DESCRIPCIÓN DE HALLAZGOS: Tráquea y bronquios principales permeables y de calibre normal. Severo compromiso enfisematoso de ambos pulmones, mayor en la regiones medias y superiores. Condensación de los segmentos basales de ambos lóbulos inferiores, mayor a derecha, asociado a leve engrosamiento de paredes bronquiales. Leve derrame pleural bilateral mayor a derecha. Grandes vasos de calibre normal. Ateromatosis aórtica. Aumento de tamaño del ventrículo derecho que sugiere sobrecarga ventricular. No se observan linfonodos hiliares o mediastínicos aumentados de tamaño.
IMPRESIÓN: Severo enfisema pulmonar. Condensación de ambos lóbulos inferiores que puede ser secundario a compromiso infeccioso. Leve derrame pleural bilateral. Signos de sobrecarga ventricular derecha. Ateromatosis aórtica.